TOMOGRAFÍA COMPUTADA DE TÓRAX
HALLAZGOS: Tráquea y bronquios principales permeables. Atelectasia y condensación del lóbulo inferior izquierdo, con ascenso diafragático ipsilateral. Atelectasia parcial de lobulo inferior derecho. Leve neumotorax izquierdo con tubo de drenaje pelural Persiste el leve compromiso intersticial inespecífico caracterizado por opacidad reticular y algunas bronquiolectasias por tracción de distribución preferente cortical y en lóbulo inferior derecho. Persiste opacidad triangular adyacente a la cisura menor, de aproximadamente 9 mm. Engrosamiento difuso de las paredes bronquiales, sin evidencia de lesiones focalizadas endoluminales. Aorta torácica con calcificación moderada de la cara superior del arco aórtico, no hay calcificaciones en la aorta ascendente. La aorta descendente presenta calcificación leve. Extensa calcificación de las arterias coronarias. Clips quirúrgicos de revascularización coronaria. Leve derrame pericárdico y escasas burbujas en torno a drenaje subcifoideo. Alambres de cerclaje esternal indemnes
IMPRESIÓN DIAGNÓSTICA: Leve neumotorax izquierdo, tubo de drenaje pleural. Atelectasia de lóbulo inferior bilateral, mayor a izquierda. Alteración pulmonar intersticial asociada a discreta alteración difusa de la vía aérea. Ateromatosis calcificada moderada del arco aórtico y aorta descendente. Opacidad triangular paracisural derecha. Extensa enfermedad ateromatosa calcificada coronaria. Leve derrame pericárdico y leve derrame pleural derecho.